Informe de TC de tórax
Hallazgos: Árbol tráqueo-bronquial principal permeable. Grandes vasos mediastínicos de trayecto y calibre normal. Calcificaciones parietales aorticas. A nivel paratraqueal inferior en posición anterior se observa linfonodo aumentado de tamaño de hasta 10mm. y un linfonodo prominente de 9mm adyacente al tronco de la arteria pulmonar. Cámaras cardiacas de amplitud conservada. Imágenes de árbol en brote, algunos nódulos centrolobulillares y bronquiectasias a nivel de língula y lobulo medio. A nivel del segmento superior del lobulo inferior izquierdo se observan áreas de vidrio esmerilado con nódulos centrolobulillares, opacidades acinares y algunas imágenes de árbol en brote. No existe evidencia de panalización. No se observa derrame pleural. Exostosis tercer arco costal izquierdo
Impresión diagnóstica: Los hallazgos descritos sugieren proceso infeccioso. Por la localización preferente en lobulo medio y língula y la asociación con bronquiectasias, cabe mencionar la posibilidad de una infección por MAC. No existe evidencia de fibrosis pulmonar.